Tomografía computada de tórax
Hallazgos: Se observa guía de vía venosa por vía yugular derecha, con extremo distal dirigido hacia vena cava inferior. Adecuada permeabilidad de ambas venas yugulares, subclavias, y de la vena cava superior al igual que la unión cavo atrial. No observo circulación venosa colateral en el tórax. Corazón y vasos mediastínicos de calibre normal. Ateroma con placas parcialmente calcificadas del arco aórtico y aorta descendente, algunas calcificaciones coronarias. Arteria pulmonar de calibre normal. Múltiples linfoadenopatías no confluentes paratraqueales y subcarinales, posiblemente reactivas. Derrame pleural bilateral de escasa cuantía. Tráquea y bronquios principales permeables, tubo traqueal bien posicionado. Moderado enfisema pulmonar de distribución preferente centrolobulillar, homogénea. Condensación atelectásica basal de ambos lóbulos inferiores.
Impresión diagnóstica: Adecuada permeabilidad la vena cava superior. Enfisema pulmonar, condensación atelectásica basal. Ateromatosis aortocoronaria.